HALLAZGOS:
Vía aérea principal permeable. Engrosamiento bronquial central. Bronquiectasias, bronquiolectasias e imágenes de impactación mucosa bilaterales, principalmente en el lóbulo superior derecho, LM y língula asociadas a densidad pulmonares centrolobulillares peribronquiales y peribronquiolares en los segmentos comprometidos. Algunas opacidades en vidrio esmerilado periféricas los segmentos basales posteriores de los lóbulos inferiores. No se observa nódulos pulmonares sospechosos. Atelectasia del lóbulo medio y atelectasia parcial de la língula. Superficies pleurales y pericardio sin alteraciones. Corazón de tamaño normal. Grandes vasos mediastínicos de trayecto y calibre normal. El tronco de la arteria pulmonar mide 29 mm. Ateromatosis cálcica de la aorta, vasos supraaórticos y arterias coronarias. Calcificaciones en la válvula aórtica. No se identifica adenopatías mediastínicas. Pequeños nódulos hipodensos tiroideos bilaterales. Leve disminución de altura de cuerpos vertebrales dorsales medios. En imágenes de abdomen superior se observa colelitiasis.

IMPRESIÓN:
Bronquiectasias bilaterales y signos inflamatorios de la vía aérea. Atelectasia del lóbulo medio. Ateromatosis cálcica de la aorta, de vasos supra-aórticos y arterias coronarias. Nódulos tiroideos bilaterales.